Tomografía computada de tórax
Descripción de hallazgos: Vía aérea principal permeable. No se observa focos de condensación ni signos sugerentes de enfermedad pulmonar difusa. No se observa derrame pleural. Grandes vasos mediastínicos de calibre conservado. Corazón de tamaño normal. Discreto aumento de grosor del pericardio. Linfonodos mediastínicos menores de 10 mm. Linfonodos axilares y supraclaviculares bilaterales aumentados de tamaño hasta 16 mm en la región cervical derecha, algunos ya presentes en estudio previo.
Impresión: Adenopatías supraclaviculares y axilares bilaterales.